Tomografía computada de tórax

Hallazgos:
Árbol traquebronquial principal permeable. Aorta ascendente mide 43 mm, descendente mide 28 mm y el tronco de la arteria pulmonar mide 20 mm, sin cambios con respecto a examen previo. Pulmones bien insuflados, no se observan focos de condensación. Nódulo pulmonar ubicado en segmento basal anterior no se visualiza ya que actualmente hay una banda atelectásica a este nivel que lo oculta. El nódulo pulmonar ubicado en segmento basal lateral derecho y el apical descritos previamente no han cambiado. Otros nódulos son muy pequeños, casi imperceptibles. No se observa derrame pleural ni neumotórax. Linfonodos mediastínicos de tamaño normal. Corazón de tamaño normal.

Impresión diagnóstica:
Examen sin cambios significativos. Uno de los nódulos no es evaluable en este control debido a la presencia de una banda atelectásica en ese nivel.